TOMOGRAFÍA COMPUTADA DE TÓRAX

HALLAZGOS:
Adecuado contraste de la arteria pulmonar y sus ramas. No se observa defectos de llene sugerentes de trombos. El tronco arterial pulmonar mide 31 mm. Cámaras cardíacas con relación VD/VI mayor de 1. No se observa derrame pericárdico. Aorta torácica permeable y de calibre normal. Derrame pleural laminar bilateral. Vía aérea principal permeable. Atelectasia parcial de los lóbulos inferiores. No se observa adenopatías. Glándula tiroides con pequeños nódulos hipodensos. No se observa lesiones óseas destructivas.

IMPRESIÓN:
Sin evidencia de tromboembolismo pulmonar. Leve dilatación de arteria pulmonar y de VD, que puede traducir hipertensión pulmonar. Atelectasias bibasales. Derrame pleural laminar bilateral.